TOMOGRAFÍA COMPUTADA DE TÓRAX
HALLAZGOS: Adecuada opacificación de la arteria pulmonar. No se observan imágenes endoluminales sugerentes de trombo. Cámaras cardiacas de tamaño conservado en la relación ventrículo derecho-ventrículo izquierdo menor a uno. Calibre de la arteria pulmonar dentro de rangos normales. Banda atelectasica en e lobulo medio. Numerosos nódulos pulmonares bilaterales de distintos tamaño, los mayores de hasta 7 mm de diámetro. Algunos han disminuido de tamaño y otros permanecen iguales con respecto a examen previo del año 2008. Árbol traqueobronquial principal permeable. No se observa derrame pericárdico ni derrame pleural. Grandes vasos mediastínicos de trayecto y calibre normal. Adenopatia subcarinal.
IMPRESIÓN: Examen negativo para tromboembolismo pulmonar. Nódulos pulmonares bilaterales, estables en tamaño.